TC de tórax
Hallazgos: Árbol traqueo-bronquial principal permeable. Enfisema centrolobulillar y paraseptal de predominio en los segmentos superiores, mayor a la derecha. Pequeñas bandas atelectásicas bibasales. Nódulo calcificado de 2 mm en el segmento superior del LID, benigno. Nódulo sólido de 4 mm paracisural en segmento medial del lóbulo medio, posiblemente linfonodo intrapulmonar. No se observa derrame pleural. Linfonodos mediastínicos paratraqueales superiores e inferiores bilaterales, prevasculares subcarinales, y paraaorticos de hasta 7 mm de diámetro menor. Linfonodos paraesofágicos de hasta 10 mm. Linfonodos cervicales inferiores de hasta 13 mm. Linfonodo retrocrural derecho de 11 mm. Corazón de tamaño normal. Pericardio sin altreraciones. Grandes vasos mediastínicos de trayecto y calibre normal. Ateromatosis calcificada de aorta, ramas supraaórticas y coronarias.
Impresión: Linfonodos mediastínicos y cervicales inferiores levemente aumentados de tamaño. Enfisema pulmonar. Ateromatosis calcificada aortocoronaria.